Informe de TC de tórax
Hallazgos: Árbol tráqueo-bronquial principal permeable. Leve engrosamiento de las paredes bronquiales bilateral. Grandes vasos mediastínicos de trayecto y calibre normales, con placas de ateroma parietales aorticas y en troncos supraaorticos. Pulmones bien insuflados, sin imágenes de condensación. Enfisema paraseptal y centrolobulillar, de predominio en lóbulos superiores, con algunas bulas apicales de hasta 55 mm a derecha. No se observa derrame pleural. No se observa linfonodos mediastínicos aumentados de tamaño. Corazón de tamaño normal. Calcificaciones en arterias coronarias. Catéter venoso yugular izquierdo con extremo en vena cava superior.
Impresión: Enfisema pulmonar. Ateromatosis calcica aortica, de troncos supraaorticos y arterias coronarias.